TC de tórax

Descripción de hallazgos:
Tráquea y bronquios principales permeables y de calibre normal. Banda atelectásica basal izquierda. No se observan focos de condensación. Superficies pleurales normales. Grandes vasos de configuración y calibre conservado. No se observan linfonodos hiliares o mediastínicos aumentados de tamaño.

Impresión:
Examen sin evidencias de neumonía.